Descripción de hallazgos: Árbol traqueo-bronquial principal permeable. No se observa focos de condensación. No se observa nódulos sospechosos. Superficies pleurales y pericardio sin alteraciones. Grandes vasos de calibre y trayecto conservados. Corazón de tamaño normal. Adenopatías mediastínicas retrotraqueales, paratraqueales superiores e inferiores derechas, paraaórticos, subaórticos y subcarinales, el de mayor tamaño a nivel subcarinal mide 17 mm. Adenopatías hiliares bilaterales, hasta 13 mm, parcialmente caracterizables en este estudio sin contraste. Todas las adenopatías descritas presentan leve disminución de tamaño respecto a examen previo. Esqueleto torácico sin lesiones traumáticas ni destructivas.
Impresión diagnóstica: Adenopatías mediastínicas e hiliares bilaterales, compatibles con sarcoidosis, de leve menor tamaño.